DESCRIPCIÓN DE HALLAZGOS:
Árbol traqueo-bronquial principal permeable. Pulmones adecuadamente insuflados, sin imágenes de condensación ni nódulos sospechosos. Engrosamiento pleural nodular multifocal bilateral incluyendo pleura diafragmática, algunas de ellas calcificadas. No se observa derrame pleural. Corazón de tamaño normal. No se observa derrame pericárdico. Calcificacion laminar del pericardio. Grandes vasos mediastínicos de trayecto y calibre normales. Algunas calcificaciones proyectadas a la válvula aórtica y ateromatosis aórtica, de vasos supraaórticos y de ramas aórticas viscerales abdominales. No se observan linfonodos mediastínicos aumentados de tamaño. Esqueleto torácico sin evidencia de lesiones traumáticas ni destructivas, con cambios degenerativos multisegmentarios.

IMPRESIÓN DIAGNÓSTICA:
Engrosamiento pleural multifocal, compatible con enfermedad pleural por exposición a asbestos. No se observa evidencia de enfermedad pulmonar intersticial por asbesto . Ateromatosis aortocoronaria y de vasos supraaórticos. Esclerosis calcificada de la valvula aórtica leve